Descripción de hallazgos:
Vía aérea principal permeable. No se observan focos de condensación. Nódulo de 4 mm en el segmento anterior del lóbulo superior izquierdo, sin cambios respecto de estudio previo. No han aparecido otros nódulos de carácter sospechoso. Superficies pleurales y pericardio sin alteraciones. Corazón de tamaño normal. Grandes vasos mediastínicos de trayecto y calibre normales. Se visualiza una leve dilatación de una arteria bronquial de hasta 4 mm, desde la aorta descendente hasta el hilio derecho, similar respecto de estudio previo. No se observan linfonodos mediastínicos aumentados de tamaño. Esqueleto torácico sin lesiones destructivas evidentes. Espondilosis dorsal multisegmentaria.

Impresión:
Pequeño nódulo pulmonar superior izquierdo, estable.